Informe de TC de tórax
Descripción de hallazgos: Tráquea y bronquios permeables, de calibre. Pulmones hipoinsuflados. Nódulo pulmonar de 8 mm en el segmento lateral del lóbulo inferior derecho, de naturaleza indeterminada. Banda atelectásicas basales bilaterales. No se observan focos de condensación. Superficies pleurales normales. Secreciones en la tráquea. Corazón aumentado de tamaño a expensas de cavidades izquierdas. La aorta ascendente mide 4.2 cm y la descendente 3.2 cm. Placa de ateroma calcificada en aorta, troncos supraaórticos y arterias coronarias. Leve engrosamiento pericárdico. Linfonodos mediastínicos de tamaño normal.
Impresión: Nódulo pulmonar basal derecho de naturaleza indeterminada. Arteriosclerosis aórtica y de arterias coronarias. Leve dilatación de aorta ascendente. Cardiomegalia.